Informe de TC de tórax

Hallazgos:
Adecuado contraste de la arteria pulmonar y sus ramas, no se observaron defectos de llenado que sugieran trombos en este territorio. El tronco arterial pulmonar mide 27 mm. Destaca la presencia de al menos 3 grandes masas hipodensas en la aurícula izquierda, que se extienden a la desembocadura de las venas pulmonares y protruyen al VI a través de la válvula mitral, sin realce significativo, ocupan aproximadamente un 80% de la cámara y determinan abombamiento del septo hacia la derecha, la mayor tamaño mide aproximadamente 6 x 4,4 cm, en relación con el septo interauricular, de densidad algo más heterogénea que las otras. Dilatación leve de las cámaras cardíacas derechas. Leve cantidad líquido pericárdico. Aorta torácica permeable de calibre normal. Discreta disminución del engrosamiento septal en las bases. Los focos de condensación y el derrame pleural permanecen sin cambios significativos. Resto del examen sin nuevos hallazgos que consignar.

Impresión:
Sin evidencias de tromboembolismo pulmonar. Extensos trombos intracavitarios en aurícula izquierda, según lo descrito. No es posible descartar lesión neoplásica subyacente, especialmente, en relación a la masa de mayor tamaño (p.ej. mixoma). Leve dilatación de cámaras cardíacas derechas. Resto sin cambios.